Tomografía computada de tórax

Hallazgos:
Árbol traqueo-bronquial principal permeable. Han aumentado los elementos de enfermedad pulmonar difusa, observándose opacidades reticulares peribroncovasculares y periféricas, asociadas a bronquiectasias y bronquiolectasias por tracción y vidrio esmerilado de distribución parcheada, en mayor extensión que en estudio previo. También han aparecido pequeños focos condensantes periféricos peribroncovasculares en los lóbulos inferiores. No se observa panalización. Pequeños nódulos calcificados en campo pulmonar derecho, benignos. No se visualiza nódulos pulmonares de aspecto sospechoso. No se observa derrame pleural ni pericárdico. Corazón de tamaño normal. Ateromatosis cálcica coronaria. Grandes vasos mediastínicos de trayecto y calibre normales. Ateromatosis cálcica aórtica y de vasos supraaórticos. Linfonodos mediastínicos de tamaño levemente aumentado, algunos parcialmente calcificados. Acuñamiento y fusión de los cuerpos vertebrales de T8 y T9. Nódulo sólido hiperdenso de 3 mm en el plano cutáneo de la pared anterior derecha del tórax (previamente medía 7 mm). Calcificación en mama derecha. Pequeña hernia hiatal por deslizamiento. Lesión focal renal derecha de aspecto quístico, de 7 cm.

Impresión:
Progresión de la enfermedad pulmonar intersticial difusa con elementos de fibrosis, con patrón inconsistente con UIP, posiblemente en contexto de mesenquimopatía. Ateromatosis aortocoronaria y de vasos supraaórticos. Aplastamiento vertebral de T8 y T9. Hernia hiatal.